TC de tórax

Hallazgos:
Examen técnicamente adecuado, con buena opacificación de la arteria pulmonar y de sus ramas principales. Defecto de llene hipodenso en rama de la arteria pulmonar para el segmento basal posterior del lóbulo inferior derecho, compatible con un trombo. Tronco de la arteria pulmonar de calibre normal, mide 23 mm No se identifican focos de condensación ni nódulos pulmonares sospechosos. Bandas atelectásicas subsegmentarias en ambas bases pulmonares. Árbol traqueo-bronquial principal permeable. Superficies pleurales y pericardio sin alteraciones. Corazón de tamaño conservado, sin signos de sobrecarga ventricular derecha. Grandes vasos mediastínicos de calibre y trayecto conservados. No se identifican adenopatías en mediastino. Esqueleto torácico sin lesión de aspecto destructivo ni infiltrativo evidentes.

Impresión:
Tromboembolismo pulmonar con compromiso segmentario en lóbulo inferior derecho, de aspecto reciente, sin signos de sobrecarga ventricular derecha.